TC de tórax

Hallazgos:
Árbol traqueobronquial principal permeable. El pequeño nódulo pulmonar ubicado en el segmento ántero-medial del lóbulo inferior izquierdo en la actualidad es prácticamente imperceptible. Persisten las pequeñas imágenes nodulares cálcicas ubicadas en el lóbulo medio. Imagen quística en el lóbulo inferior izquierdo de 11 mm sin cambios significativos. El área hipodensa del lóbulo inferior izquierdo, presente en examen previo pudiese corresponder a una región de atrapamiento aéreo. Corazón de tamaño normal. Aorta de trayecto y calibre habitual. No se observan linfonodos mediastínicos. El estudio en ventana ósea hace evidente múltiples lesiones líticas en patrón moteado, que compromete principalmente los cuerpos vertebrales y escápula. Catéter de quimioterapia ingresando por vena subclavia derecha y con su extremo distal en vena cava superior.

Impresión diagnóstica:
Lesiones líticas óseas múltiples, sugerentes de mieloma múltiple, sin embargo no ha presentado cambios significativos respecto a examen previo.